Informe de TC de tórax
Descripción de hallazgos: Tráquea y bronquios permeables, de calibre conservado. No se observan focos de condensación. Persisten pequeños nódulos pulmonares descritos previamente, dos de ellos ubicados en el lóbulo superior izquierdo (imagen 94 y 99) y uno en el lóbulo medio (imagen 189), los que no presentan cambios significativos. Tenues opacidades reticulares basales y periféricas, de predominio a derecha, sin variaciones respecto a estudio anterior. No se observa derrame pleural. Pericardio sin alteraciones. Corazón de tamaño normal. Ateromatosis cálcica de arterias coronarias. Leve aumento de calibre de la aorta ascendente, mide hasta 42 mm, sin cambios. Resto de grandes vasos mediastínicos de trayecto y calibre normales. Ateromatosis cálcica de aorta y tronos supra-aorticos. Persisten linfonodos hiliares derechos y mediastínicos aumentados de tamaño, el mayor de ellos paratraqueal derecho de 12 mm, sin cambios significativos. Reservorio de quimioterapia con catéter venoso central izquierdo con extremo distal en tronco venoso braquiocefálico izquierdo. Esqueleto torácico sin lesiones destructivas ni infiltrativas. Cambios quirúrgicos de gastrectomía.
Impresión diagnóstica: Pequeños nódulos pulmonares estables. Linfonodos hiliares derechos y mediastínicos aumentados de tamaño, sin cambios. Tenues opacidades con patrón reticular sin cambios significativos respecto a estudio previo, que podrían reflejar mínimos cambios fibróticos. Dilatación de la aorta ascendente sin variaciones. Ateromatosis aorto-coronaria.